Hallazgos:
Árbol tráqueo-bronquial principal permeable. Grandes vasos mediastínicos de trayecto y calibre normal. Pulmones bien insuflados, sin nódulos. Imagen de condensación en el segmento anterior del lóbulo superior derecho asociada a densidades centrolobulillares con configuración en árbol en brote en el parenquima pulmonar adyacente No se observa derrame pleural. Linfonodos en hilio derecho con centro necrótico. Corazón de tamaño normal.

Impresión:
Compatible con foco neumónico en el segmento anterior del LSD. Considerar TBC entre los diagnosticos diferenciales.